Informe de TC de tórax
Descripción de hallazgos: Pulmones hipoinsuflados. Tráquea y bronquios principales con secreciones. En el lóbulo inferior izquierdo se identifica una condensación basal asociada a opacidades nodulares centrolobulillares. En el segmento superior de la língula se identifica un nódulo sólido hacia la periferia de 3 mm. Superficies pleurales lisas. Corazón de tamaño normal. Pericardio sin alteraciones. Grandes vasos mediastínicos de calibre conservado. El tronco de la arteria pulmonar mide 30 mm. Se identifican algunas placas de ateroma calcificadas en aorta torácica. Se identifican linfonodos, subcarinales e hiliares aumentados de tamaño, miden hasta 10 mm. No se identifican lesiones óseas destructivas.
Impresión: Condensación en el lóbulo inferior izquierdo con aspecto de neumonia. Pequeño nódulo língular, de naturaleza indeterminado. Adenopatías mediastínicas y hiliares.